TC de tórax

Hallazgos:
Masa pulmonar de contornos lobulados en el lóbulo inferior izquierdo, de aproximadamente 5.4 cm de diámetro en el eje mayor, comprometiendo fundamentalmente el segmento basal posterior y basal antero medial. Se contrasta en forma heterogénea con el medio de contraste. En la base contacta ampliamente con la cúpula frénica en una extensión de aproximadamente 4 cm. Adenopatía de 10 mm de diámetro en relación a la vena pulmonar inferior izquierda. No se observa linfonodos mediastínicos aumentados de tamaño. En el segmento apical del lóbulo superior derecho se identifica una opacidad nodular tenue de aproximadamente 10 mm de diámetro, con algunas imágenes de bronquios permeables en su espesor. Nódulo de 5 mm de diámetro de atenuación mixta en el segmento apico posterior del lóbulo superior izquierdo. Nódulo periférico adosado a la superficie pleural de aproximadamente 10 mm de diámetro en el segmento posterior del lóbulo superior derecho. Nódulo periférico adosado a la superficie pleural de aproximadamente 4 mm de diámetro en el segmento apico posterior del lóbulo superior izquierdo. Pequeño nódulo pulmonar calcificado en el lóbulo superior derecho. Placas calcificadas en las paredes aórticas. Arteria pulmonar de calibre normal. Cámaras cardiacas de tamaño normal. No se observa derrame pleural ni derrame pericárdico.

Impresión:
Masa del lóbulo inferior izquierdo de aspecto neoplásico. Los nódulos con atenuación en vidrio esmerilado y nódulo de atenuación mixta en ambos lóbulos superiores son imágenes sospechosas de malignidad. Los nódulos pulmonares adosados a la superficie pleural y el nodulo calcificado tienen aspecto benigno.